TOMOGRAFÍA COMPUTADA DE TÓRAX
DESCRIPCIÓN DE HALLAZGOS: Árbol traqueo-bronquial principal permeable. Pulmones sin imágenes de condensación ni nódulos sospechosos. Superficies pleurales y pericardio sin alteraciones. Corazón de tamaño normal. Grandes vasos mediastínicos de trayecto y calibre normal. No se observan linfonodos mediastínicos mayores de 10 mm. Espondilosis dorsal y nódulos de Schmörl. Esqueleto torácico sin lesiones traumáticas ni infiltrativas.
IMPRESIÓN DIAGNÓSTICA: Examen sin hallazgos sugerentes de diseminación torácica.